Hallazgos: Árbol traqueo-bronquial principal permeable. Pulmones sin imágenes de condensación. Fina banda atelectásica subsegmentaria en la língula. Pequeña opacidad en vidrio esmerilado en segmento posterior del lóbulo superior derecho (imagen 74) y opacidad alargada paracisural en segmento superior del lóbulo inferior derecho (imagen 92), sin cambios respecto a estudios previos. Superficies pleurales y pericardio sin alteraciones. Corazón de tamaño normal. Grandes vasos mediastínicos de trayecto y calibre normales. No se observan linfonodos mediastínicos aumentados de tamaño. Lóbulo tiroideo derecho aumentado de tamaño con extensión posterior y caudal, con extremo inferior en el mediastino superior. Reservorio de quimioterapia en pared torácica derecha, con extremo distal en vena cava superior. Esqueleto torácico sin lesiones traumáticas ni infiltrativas evidentes. Cambios degenerativos de la columna dorsal.
Impresión diagnóstica: Examen sin hallazgos sugerentes diseminación endotorácica y sin cambios significativos con respecto a estudios previos.